TC de tórax

Hallazgos:
Árbol tráqueo-bronquial principal permeable. Grandes vasos mediastínicos de trayecto y calibre normal. Pulmones bien insuflados, sin sombras de condensación. Pequeño nodulo de 4 mm en el segmento basal posterior del lobulo inferior derecho. Se observan algunas imágenes de enfisema paraseptal en lóbulo superior derecho. No se observa derrame pleural. No se observa linfonodos mediastínicos aumentados de tamaño. Corazón de tamaño normal.

Impresión:
Enfisema paraseptal en lobulo superior derecho. Pequeño nodulo de naturaleza indeterminada en el lobulo inferior derecho.